Informe de TC de tórax
Descripción de hallazgos: Se compara con tomografía previa del 14.10.2009. Se eligen aquellos nódulos mayores de 10 mm del examen previo. El del segmento apical del lobulo superior derecho mide 1,75 cm (medía 1,5 cm). El del segmento anterior del lobulo superior izquierdo mide 1,5 cm (medía 1,26 cm). El del segmento anterior del lobulo superior derecho mide 1,55 cm (medía 1,52). El del segmento basal lateral del lobulo inferior izquierdo mide 1,73 cm (medía 1,47). El del segmento lingular inferior mide 1,5 cm (medía 1 cm). Varias lesiones que eran menores de 1 cm de diámetro en control previo, actualmente han superado ese diámetro y apareció al menos un nódulo pulmonar nuevo. No se observa linfonodos mediastínicos aumentados de tamaño. Árbol traqueobronquial permeable. Cámaras cardiacas de tamaño normal. No se observa derrame pleural.